Hallazgos:
Árbol traqueo-bronquial principal permeable. No se identifican imágenes de condensación ni nódulos de carácter sospechoso. No se observa derrame pleural, derrame pericárdico ni neumotórax. Corazón de tamaño normal. Grandes vasos mediastínicos de trayecto y calibre normales. No se observan linfonodos mediastínicos aumentados de tamaño. Esqueleto torácico sin lesiones traumáticas infiltrativas evidentes.

Impresión:
Examen sin hallazgos patológicos.